Informe de TC de tórax

Hallazgos:
Vía aérea central permeable. No se observa imagen de condensación. Nódulo sólido de 6 mm en el segmento basal lateral del lóbulo inferior derecho (imagen 249), visible en tomografía de abdomen previa, el cual presenta similar tamaño, sin cambios. Nódulo sólido 5 mm en el segmento posterior del lóbulo superior derecho (Imagen 137). Nódulo sólido calcificado de 4 mm en el segmento apicoposterior (imagen 115). Nódulo de 3 mm basal posterior izquierdo. (Imagen 211). Superficies pleurales y pericardio sin alteraciones. Corazón de tamaño normal. Placa ateromatosa calcificada en el arco aórtico. Resto de grandes vasos mediastínicos sin alteraciones. Tronco de la arteria pulmonar de 23 mm de diámetro. No se observa linfonodos mediastínicos aumentados de tamaño. Imagen con densidad partes blandas en la región mediastínica posterior izquierda adyacente a los cuerpos vertebrales, los cuales contacta, sin signos de invasión de estructuras vecinas, homogénea y de contornos bien delimitados, sin calcificaciones, mide 62 x 26 x 11 mm. Esqueleto torácico sin lesiones destructivas evidentes. Leve aumento de tamaño del tejido glandular mamario bilateral, mayor derecha.

Impresión:
Nódulos pulmonares bilaterales de naturaleza indeterminada. El nódulo pulmonar basal derecho visible en tomografía previa no presenta cambios. Masa de partes blandas alargada paravertebral izquierda que puede estar en contexto de su enfermedad por cadenas livianas. Ateromatosis aórtica.